Hallazgos: Examen técnicamente adecuado, con buena opacificación de la arteria pulmonar y sus ramas. No se observa defectos de llene en el árbol arterial pulmonar compatibles con trombos. Tronco de la arteria pulmonar de 26 mm de diámetro. Cámaras cardiacas de tamaño conservado, con relación VD/VI < 1. Grandes vasos mediastínicos sin alteraciones. No se observa linfonodos mediastínicos aumentados de tamaño. Superficies pleurales y pericardio sin alteraciones. Árbol traqueo-bronquial principal permeable. No se identifica imágenes de condensación ni nódulos. Leve derrame pleural izquierdo y atelectasia lobar inferior pasiva subsegmentaria. Esqueleto torácico sin lesiones. Incidentalmente en los segmentos visibles abdominales, se reconoce un tubo de drenaje en el hipocondrio izquierdo con extremo distal subdiafragmático. Neumoperitoneo peri hepático, de menor cuantía que TC de abdomen y pelvis de hace cinco días.
Impresión: Examen sin evidencia de tromboembolismo pulmonar. Leve derrame pleural izquierdo y atelectasia subsegmentaria. Neumoperitoneo.